Hallazgos:
Árbol traqueo-bronquial principal permeable. Pulmones adecuadamente insuflados, sin nódulos sospechosos evidentes. Múltiples opacidades parcheadas en vidrio esmerilado y pequeños focos de condensación bilaterales de distribución periférica y de predominio en lóbulos inferiores y segmentos posteriores, con algunos signos de organización. No se identifica neumotórax ni derrame pleural. Corazón de tamaño normal. No se observa derrame pericárdico. Grandes vasos mediastínicos de trayecto y calibre normales. Ateromatosis aórtica y de vasos supraaórticos. No se observan linfonodos mediastínicos ni axilares aumentados de tamaño. Esqueleto torácico sin lesiones traumáticas ni infiltrativas evidentes.

Impresión:
Hallazgos tomográficos altamente sugerentes de neumonía por COVID-19. Ateromatosis aórtica y de vasos supraaórticos.